TC de tórax

Hallazgos:
Tubo endotraqueal con extremo distal a 33 mm de la carina. Bronquio fuente izquierdo disminuido de calibre por compresión extrínseca, con secreciones en el lumen y obliteración hacia distal. Moderado derrame pleural bilateral, con densidad de agua, sin signos de loculación. Tubos de drenaje mediastínicos ingresando vía subxifoidea. Acentuada disminución del volumen pulmonar, con atelectasia casi completa del pulmón izquierdo y del lóbulo inferior derecho. Marcada cardiomegalia que ocupa gran parte del hemitórax izquierdo. La aurícula y ventrículos derechos se observan comprimidos de manera extrínseca por una colección mediastínica heterogénea, de 87 x 65 x 11 mm, con características de un hematoma. Prótesis valvular mitral. Electrodos de estimulación epicárdicos. Moderado derrame pericárdico con densidad hemática. Vías venosas centrales derechas (2), ambas con extremo distal en vena cava superior. Catéter de ECMO con extremo en vena cava inferior. No hay medio de contraste en la circulación arterial pulmonar ni en la vena innominada. Sonda enteral con extremo distal infradiafragmático. Calcificación en los tejidos blandos retroesternales izquierdos, inespecífica. Asas de esternotomía continuas. Acentuado edema de las partes blandas de la pared torácica y abdominal.